TOMOGRAFÍA COMPUTADA DE TÓRAX

DESCRIPCIÓN DE HALLAZGOS:
Árbol traqueo bronquial principal permeable. Pulmones adecuadamente insuflados, no se observan focos de condensación. Nódulo sólido pulmonar de 4 mm en el segmento basal lateral del lóbulo inferior izquierdo, de aspecto indeterminado. Pequeñas densidades que corresponden a impactaciones mucosas en bronquios subsegmentarios derechos. Superficie pleural y pericárdica sin alteraciones. Corazón de tamaño conservado. Vasos mediastínicos de calibre y trayecto conservados. Ateromatosis cálcica aorto-coronaria y de vasos supraaórticos. Linfonodos mediastínicos de tamaño conservado. Esqueleto torácico sin lesiones traumáticas ni sustitutivas.

IMPRESIÓN:
Nódulo pulmonar izquierdo de aspecto indeterminado. Ateromatosis aorto-coronaria y de vasos supraaórticos.